HALLAZGOS:
Árbol tráqueo-bronquial principal permeable. Grandes vasos mediastínicos de trayecto y calibre normal. Pulmones bien insuflados, sin sombras de condensación. Pequeños nodulos pulmonares, sin variaciones. No se observa derrame pleural. No se observa linfonodos mediastínicos aumentados de tamaño. Nódulo en el cuarto espacio intercostal izquierdo, sin variaciones. Corazón de tamaño normal. Ateromatosis cálcica de la aorta y arterias coronarias.

IMPRESIÓN:
Control de tumor renal operado, sin cambios significativos con respecto a estudio previo.